TC de tórax

Hallazgos:
La tráquea y los bronquios principales permeables. No observo nódulos pulmonares sospechosos. Hay una pequeña lesión nodular sub sólida en el segmento basal lateral del lóbulo inferior izquierdo (imagen 164), que era apenas perceptible en el estudio previo, mide aproximadamente 4 mm. Aorta y arteria pulmonar de calibre normal y permeable. No observo adenopatías mediastínicas, linfonodos para traqueales de menos de 10 mm. Reservorio de quimioterapia subcutáneo. Pared torácica superior izquierda, con extremo distal de catéter en vena cava superior. No hay derrame pleural ni pericárdico. Persiste un compromiso difuso del esqueleto caracterizado por esclerosis con compromiso tanto axial como apendicular.

Impresión:
Control de neoplasia diseminada de la próstata, con alteración difusa del esqueleto que ha permanecido estable. Pequeña opacidad nodular en lóbulo inferior izquierdo que puede ser de origen inflamatorio. No observo nuevas lesiones sospechosas de implantes. INFORME PACIENTE PROTOCOLO SEGÚN RECIST LESIONES TARGET No hay LESIONES NO TARGET Nº Órgano Subsitio 1 esqueleto Presente X LESIONES NUEVAS No hay.